TC DE TÓRAX
HALLAZGOS: Vía aérea principal permeable. No se observa imágenes de condensación. Nódulos de 4 mm en el segmento apical del lóbulo superior derecho. Nódulo de 2 mm en segmento posterior del lóbulo superior derecho. Nódulo de 3 mm en su segmento basal posterior del lóbulo inferior derecho. Tres nódulos subpleurales, el mayor de 7 mm en el lóbulo inferior izquierdo. Opacidad nodular con broncograma aéreo de 8 mm en segmento apical del lóbulo superior derecho. No se observa derrame pleural ni neumotórax. Grandes vasos mediastínicos de calibre y trayecto normales, con algunas placas de ateroma parietales aórticas. Corazón de tamaño conservado. No se observa linfonodos mediastínicos mayores de 10 mm. Pequeña hernia hiatal por deslizamiento.
IMPRESIÓN: Nódulos pulmonares bilaterales de naturaleza indeterminada. Ateromatosis cálcica aórtica. Pequeña hernia hiatal por deslizamiento.